Hallazgos: Árbol traqueo-bronquial principal permeable. Engrosamiento bronquial difuso con escasos tapones mucosos. Dilatación bronquial a aislada en el lóbulo inferior derecho y banda atelectásica a este nivel. No se observan focos de condensación. Opacidades en vidrio esmerilado del lóbulo inferior izquierdo y segmento anterior del lóbulo superior derecho, inespecíficas. No se observan nódulos sospechosos. Superficies pleurales normales, sin derrame. Grandes vasos mediastínicos de trayecto y calibre normales. No se observan linfonodos mediastínicos aumentados de tamaño. Esqueleto torácico sin lesiones traumáticas ni infiltrativas evidentes.
Impresión: Opacidades bilaterales en vidrio esmerilado, de aspecto inflamatorio. Signos de irritación bronquial compatibles con diagnóstico de base.